Tomografía computada de tórax
Antecedentes clínicos: Linfoma del sistema nervioso central. Control de tratamiento con quimioterapia.
Descripción de hallazgos: Árbol traqueo-bronquial principal permeable. Engrosamiento difuso de las paredes bronquiales y pequeñas impactaciones mucosas de la vía aérea distal. Pulmones adecuadamente insuflados, sin imágenes de condensación. Tenues opacidades reticulares basales y periféricas, bilaterales de predominio a derecha y algunas bandas parenquimatosas gruesas, sin panalización No se observa nódulos de aspecto sospechoso. Leve enfisema pulmonar paraseptal. Placas pleurales calcificadas en la pared lateral y cúpula diafragmática derechas. Resto de superficies pleurales y pericardio sin alteraciones. No se observa derrame. Grandes vasos mediastínicos de trayecto y calibre normal. Calcificaciones parietales en la aorta. Corazón de tamaño normal. No se observan linfonodos mediastínicos aumentados de tamaño. No se observa lesiones óseas traumáticas ni destructivas en el esqueleto torácico. Reservorio en pared torácica anterior derecha, con extremo distal de catéter en vena cava superior.
Impresión: Placas pleurales calcificadas derechas y tenue retículo bibasal, que puedieran corresponder a enfermedad pleuropulmonar relacionada a asbesto. Ateromatosis aórtica. Leve enfisema pulmonar.